Hallazgos: Árbol traqueo-bronquial principal permeable. Imágenes de impactación mucosa en língula. Escasos quistes enfisematosos biapicales. No se identifican imágenes de condensación ni nódulos pulmonares mayores de 4 mm. Banda atelectásica y bronquiectasia por tracción en segmento medial del lóbulo medio, de aspecto cicatricial. Pericardio y superficies pleurales sin alteraciones. Grandes vasos mediastínicos de calibre y trayecto conservados. Corazón de tamaño normal. No se identifican linfonodos mediastínicos ni axilares aumentados de tamaño. Linfonodo paracardíaco derecho de 5 mm. Esqueleto torácico sin lesiones de aspecto destructivo ni infiltrativo evidentes.
Impresión: Linfonodo paracardíaco derecho, de naturaleza indeterminada.